Tomografía computada de tórax
Hallazgos: Árbol traqueobronquial principal permeable. Grandes vasos mediastínicos de trayecto y calibre normal. Compromiso pulmonar difuso bilateral de predominio subpleural y en las bases, caracterizado por áreas de retículo, engrosamiento septal y panalización, asociada a bronquiolectasias por tracción. Nódulo pulmonar de 5 mm en la língula. No se observa derrame pleural. Linfonodos mediastínicos aumentados de tamaño, hasta 20 mm. Linfonodo paracardiaco de 8 mm. Corazón de tamaño normal. Ateromatosis aórtica y de arterias coronarias.
Impresión diagnóstica: Enfermedad pulmonar intersticial. Los hallazgos descritos son compatibles con UIP. Linfonodos mediastínicos aumentados de tamaño. Nódulo pulmonar de naturaleza indeterminada.